Descripción de hallazgos: Árbol tráqueo-bronquial principal permeable, con secreciones mucosas en el lumen de la tráquea. No se observa focos de condensación. Nódulo calcificado de 14 mm en segmento apical del LSD, benigno y pequeños nódulos bilaterales menores de 3 mm. Fenómenos atelectásicos subsegmentarios bibasales, en lóbulo medio y língula. No se observa derrame pleural. Cámaras cardiacas de tamaño conservado. Derrame pericárdico severo, con densidad líquida y bolsillo mayor de 23 mm. Tronco de la arteria pulmonar de calibre normal. Aorta ascendente de 44 mm y Aorta descendente de 32 mm. Ateromatosis aórtica, coronaria y de troncos supraórticos. Linfonodos mediastínicos menores de 10 mm. Linfonodos supraclaviculares bilaterales de hasta 10 mm. Fracturas costales izquierdas antiguas. Imágenes calcificadas en el parénquima hepático.
Impresión: Derrame pericárdico severo. Dilatación de aorta ascendente. Ateromatosis aórtica, de troncos supraaórticos y coronaria. Linfonodos supraclaviculares levemente aumentados de tamaño.